Descripción de hallazgos:
Árbol tráqueo-bronquial principal permeable. Pulmones bien insuflados, sin sombras de condensación. Nódulos pulmonares menores de 3 mm, dos en segmento apical del lóbulo superior derecho y otro subpleural en segmento lateral del lóbulo medio. Pequieños nodulos pulmonares calcificados en el lobulo inferior izquierdo. No se observa derrame pleural. Linfonodos mediastínicos de hasta 6 mm en localizaciones pretraqueales, prevasculares. Corazón de tamaño normal. Grandes vasos mediastínicos de trayecto y calibre normal. Calcificaciones parietales de la aorta.

Impresión diagnóstica:
Pequeños nódulos pulmonares de naturaleza indeterminada. Ateromatosis calcica de la aorta.